Hallazgos: Árbol traqueo-bronquial principal permeable. Pulmones adecuadamente insuflados, sin imágenes de condensación. Nódulos pulmonares en el segmento basal posterior del lóbulo inferior derecho de 4 y 5 mm (imágenes 225 y 275 respectivamente). Nódulo de 4 mm en el segmento anterior del lóbulo superior izquierdo (imagen 104) y nódulo de 3 mm en el segmento basal posterior del lóbulo inferior izquierdo (imagen 189). No se identifica derrame pleural. Corazón de tamaño normal. Pericardio sin alteraciones. Grandes vasos mediastínicos de trayecto y calibre normales. No se observan linfonodos mediastínicos aumentados de tamaño. Esqueleto torácico sin lesiones traumáticas ni infiltrativas evidentes. Presencia de tejido tímico en mediastino anterior, posiblemente por hiperplasia.
Impresión: Nódulos pulmonares bilaterales de naturaleza indeterminada.